Hallazgos:
Árbol traqueo-bronquial principal permeable. Bronquiolectasias aisladas en el lóbulo inferior derecho. Pulmones adecuadamente insuflados, sin imágenes de condensación. Atelectasias subsegmentarias en lóbulos inferiores. Pequeño nódulo calcificado de 3 mm en segmento posterior de lóbulo superior derecho (imagen 75), benigno. No se observa nódulos sospechosos. Superficies pleurales y pericardio sin alteraciones. Corazón de tamaño normal. Ateromatosis cálcica de arterias coronarias. La aorta ascendente mide 40 mm. Calcificaciones parietales en arco aórtico y aorta descendente. Linfonodos mediastínicos e hiliares izquierdos calcificados. Esqueleto torácico sin lesiones traumáticas ni infiltrativas evidentes. Marcapaso bicameral con electrodos en aurícula y ventrículo derechos.

Impresión:
Ateromatosis aortocoronaria. Leve dilatación de aorta ascendente.